Tomografía computada de tórax

Hallazgos:
Árbol traqueo-bronquial principal permeable. Leve engrosamiento bronquial bilateral. Cambios cicatriciales apicales derecho. No se observan imágenes de condensación. Opacidades en vidrio esmerilado bilaterales, con predominio en LSI, gran parte de ellas peribronquiales. Atelectasias subsegmentarias apicales derechas. Enfisema pulmonar centrolobulillar, de predominio en lóbulos superiores. Nódulo pulmonar de 4 mm en lóbulo medio (imagen 191), y pequeño nódulo calcificado de 2 mm en segmento anterior del LSD (imagen 79), de aspecto benigno. Superficies pleurales y pericardio sin alteraciones. Corazón de tamaño normal. Grandes vasos mediastínicos de trayecto y calibre normales. Ateromatosis calcificada aortica y de vasos supraaórticos. Pequeña calcificación en arteria circunfleja. No se observan linfonodos mediastínicos aumentados de tamaño. Esqueleto torácico sin lesiones destructivas y/o infiltrativas evidentes. Colelitiasis como hallazgo incidental.

Impresión diagnóstica:
Enfisema pulmonar. Opacidades en vidrio esmerilado bilaterales, de aspecto inflamatorio-infeccioso. Atelectasias subsegmentarias a derecha. Pequeño nódulo pulmonar del lóbulo medio, inespecífico. Ateromatosis aórtica y coronaria.